Hallazgos:
En este estudio ha disminuido neumotórax bilateral, solo persiste laminar en regiones basales Árbol tráqueo-bronquial principal permeable. Enfisema paraseptal y centrolobulillar de predominio en lóbulos superiores. Ha disminuido levemente el extenso enfisema subcutáneo del cuello, pared torácica, pared abdominal, extremidades superiores y mediastino. Leve derrame pleural bilateral. Grandes vasos mediastínicos de trayecto normal. Placas de ateroma calcificadas en aorta y arterias coronarias. No se observa linfonodos mediastínicos aumentados de tamaño. Corazón aumentado de tamaño normal. Tubo pleural a derecha con extremo distal paramediastínico a nivel de la carina. Se ha retirado tubo pleural a izquierda. Catéter venoso yugular derecho con extremo insinuado en tronco venoso braquiocefálico. Suturas metálicas de esternotomía continuas.

Impresión:
Resolución del neumotórax descrito en examen previo. Enfisema subcutáneo y mediastínico. Leve derrame pleural bilateral, sin cambios. Enfisema pulmonar.